TOMOGRAFÍA COMPUTADA DE TÓRAX
DESCRIPCIÓN DE HALLAZGOS: Múltiples adenopatías cervicales, mediastínicas de ubicación paratraqueal superior e inferior, subcarinales y prevasculares e hiliares bilaterales, de similar tamaño y demás características respecto de control previo. No se observa nuevas adenopatías. Respecto del parénquima pulmonar no hay signos de fibrosis ni áreas de relleno alveolar. Muy escasos nódulos pulmonares no calcificados, cuyo diámetro no supera los 3 mm y que no han variado significativamente respecto de control previo. No hay derrame pleural. Corazón de tamaño normal. No observo alteraciones pericárdicas. Aorta y arteria pulmonar de calibre normal.
IMPRESIÓN DIAGNÓSTICA: Control de sarcoidosis, de expresión primordialmente mediastínica, sin variaciones significativas respecto a tomografía computada previa.